Descripción de hallazgos: Tráquea y bronquios fuentes permeables. Engrosamiento de las paredes bronquiales. Ocupación por secreciones de bronquio segmentario y bronquios subsegmentarios anteriores del lóbulo superior izquierdo, asociado a atelectasias en banda hacia distal, que se corresponden con la opacidad descrita en la radiografía previa. Atelectasias subsegmentarias en lóbulo medio, lóbulo inferior derecho y língula. Tenues densidades en vidrio esmerilado centrolobulillares periféricas en el segmento basal lateral del lóbulo inferior izquierdo. No se observa nódulos sospechosos. Superficies pleurales y pericardio sin alteraciones. Corazón de tamaño normal. Ateromatosis calcificada aórtica y vasos supraaórticos. Grandes vasos mediastínicos de trayecto y calibre normal. No se observa linfonodos mediastínicos mayores a 10 mm. Esqueleto torácico sin lesiones traumáticas ni infiltrativas evidentes. Nódulo tiroideo derecho de 15 mm.
Impresión: Cambios de aspecto inflamatorio de la vía aérea distal a izquierda. Ateromatosis aórtica y vasos supraaórticos. Nódulo tiroideo derecho.